TOMOGRAFÍA COMPUTADA DE TÓRAX
DESCRIPCIÓN DE HALLAZGOS: Se observa un adecuado contraste de la arteria pulmonar y sus ramas principales, la cual presenta un diámetro de 29 mm previo a su bifurcación. No se observan defectos de llene sugerentes de trombos. Corazón de adecuado tamaño. Aorta de trayecto y calibre habitual, algunas placas de ateromas. No se observan linfonodos mediastínicos. Árbol traqueo bronquial principal permeable. No se observan masas ni condensaciones pulmonares. No se observan signos de derrame pleural ni neumotórax. Nódulo tiroideo izquierdo de aproximadamente 8 mm. Imagen hipodensa renal izquierda de 26 mm, que podría corresponder a un quiste simple.
IMPRESIÓN: Examen negativo para TEP. Nódulo tiroideo izquierdo. Ateromatosis de la aorta torácica. Imagen hipodensa renal izquierda que podría corresponder a un quiste simple.